Descripción de hallazgos:
Vía aérea principal permeable. Focos de vidrio esmerilado parcheados predominantemente periféricos en todos los lóbulos pulmonares, con mayor compromiso de los lóbulos inferiores. No se observa focos de condensación. Algunas bandas parenquimatosas posiblemente residuales en el segmento apicoposterior del lóbulo superior izquierdo. Nódulo ovalado con prolongación pleural en la periferia del segmento apicoposterior de lóbulo superior izquierdo de 7 mm, con aspecto a linfonodo intrapulmonar. No se observa derrame pleural ni neumotórax. Grandes vasos mediastínicos de calibre normal. Algunas calcificaciones parietales en la aorta descendente. Corazón de tamaño normal, no se observa derrame pericárdico. Muy pequeña hernia hiatal por deslizamiento. Sin lesiones óseas de carácter agresivo. Disminución difusa de la densidad hepática. Cálculo calcificado de 4 mm en el seno renal izquierdo, sin hidronefrosis.

Impresión:
Hallazgos pulmonares altamente sugerentes de neumonía por Covid 19. Ateromatosis aórtica. Esteatosis hepática difusa. Nefrolitiasis izquierda no obstructiva.